TC de tórax
Hallazgos: Examen técnicamente adecuado, con buena opacificación de la arteria pulmonar y sus ramas. No se observan defectos de llene en el árbol arterial pulmonar compatibles con trombos. Tronco de la arteria pulmonar de 27 mm de diámetro. Cámaras cardiacas de tamaño conservado, con relación VD/VI < 1. Aorta elongada y tortuosa con extensas placas ateromatosas parcialmente calcificadas en Aorta toráxica, abdominal y vasos supra aórticos, con discreta dilatación aneurismática en tercio proximal de arteria subclavia izquierda de 17 mm y algunas placas de superficie irregular, sugerente de ulceración en tercio distal de aorta torácica y proximal de aorta abdominal de 4,6 x 0,7 cm en sus ejes mayores. No se observan linfonodos mediastínicos aumentados de tamaño. Árbol traqueo-bronquial principal permeable. Moderado derrame pleural izquierdo y laminar derecho con condensación atelectásica basal izquierda. Nódulo tiroideo izquierdo de de 6 mm.
Impresión diagnóstica: Examen sin evidencias de tromboembolismo pulmonar. Moderado derrame pleural izquierdo y laminar derecho con condensación atelectásica basal izquierda. Aorta elongada y tortuosa con placas ateromatosas parcialmente calcificadas algunas superficie irregular, sugerente de ulceración, en sitios descritos. Discreta dilatación aneurismática en tercio proximal de arteria subclavia izquierda. Nódulo tiroideo izquierdo.